TC de tórax
Descripción de hallazgos: Árbol traqueo-bronquial principal permeable. Pulmones con pérdida de la arquitectura normal caracterizada por disminución del volumen pulmonar, patrón reticular bilateral de predominio periférico parchado, con bronquiectasias y bronquiolectasias por tracción, algo mayor a izquierda. Escasas zonas de atenuación en vidrio esmerilado en LSD. No se observa panalización. Respeto relativo de los senos costofrénicos posteriores. No se observan nódulos pulmonares sospechosos. Superficies pleurales y pericardio sin alteraciones. No se observa derrame pleural. Corazón de tamaño conservado. Grandes vasos mediastínicos de trayecto y calibre normales. Aorta ascendente mide 35mm y el tronco de la arteria pulmonar 30 mm de diámetro. Adenopatías mediastínicas subaórtica y paratraqueal inferior izquierda, de hasta 11 mm y 10mm respectivamente. Linfonodos hiliares bilaterales de hasta 13 mm. Pequeña hernia hiatal por deslizamiento. Esqueleto torácico sin lesiones destructivas. Vesícula de paredes calcificadas.
Impresión: Enfermedad pulmonar intersticial fibrótica, sin características típicas de UIP. Se sugiere considerar causas secundarias. Adenopatías mediastínicas de aspecto reactivo. Vesícula en porcelana.